TC DE TÓRAX
HALLAZGOS: Tráquea y árbol bronquial derecho permeable. Neumonectomía izquierda con desviación de estructuras mediastínicas hacia la izquierda e hiperinsuflación compensatoria del pulmón derecho. Espacio post neumonectomía izquierdo con pared pleural engrosada difusamente, con contenido líquido, sin cambios respecto a estudio previo. Moderado enfisema paraseptal y centrolobulillar. No se observa focos de condensación. No se identifica nódulos sospechosos en el pulmón derecho. Superficie pleural derecha sin alteraciones, sin derrame. Corazón de tamaño normal. Pericardio sin alteraciones. Grandes vasos permeables. Algunas calcificaciones aórticas. No se observa adenopatías mediastínicas. Espondilosis dorsal. No se observa lesiones infiltrativas óseas. Cambios postquirúrgicos en pared torácica izquierda. Reservorio de quimioterapia en hemitórax derecho con catéter con extremo distal en vena cava inferior.
IMPRESIÓN DIAGNÓSTICA: Cambios post neumonectomía izquierda. Enfisema pulmonar moderado.